DESCRIPCIÓN DE HALLAZGOS: Árbol tráqueo-bronquial principal permeable. No se identifica focos de condensación. Se identifica múltiples nódulos pequeños calcificados de predominio en las bases, mayor a derecha. Leve aumento atenuación en vidrio esmerilado y retículo de predominio basal derecho, sin otros hallazgos asociados. No se identifica linfonodos mediastínicos aumentados de tamaño. No se observa neumotórax, derrame pleural ni pericardico Como variante anatómica se observa una arteria subclavia aberrante. No se identifica linfonodos mediastínicos aumentados de tamaño. No se observa lesiones óseas traumáticas ni destructivas.
IMPRESIÓN DIAGNÓSTICA: Pequeños nódulos calcificados sin cambios respecto de examen previo. Leve retículo y vidrio esmerilado basal, que puede estar en el contexto de una enfermedad intersticial inicial.